Descripción de hallazgos:
Dos nódulos periféricos de aproximadamente 3 mm. y 2 mm. en el segmento anterior del lóbulo superior izquierdo. Nódulo paracisural de 3 mm. de diámetro en el segmento ápico posterior del lóbulo superior izquierdo. Dos nódulos de 3 mm en el segmento lingular superior, uno adosado a la superficie pleural . Dos nódulos de 4 mm. y 3 mm de diámetro en el segmento anterior del lóbulo superior derecho. Nódulo de 5 mm. de diámetro en el segmento basal anterior del lóbulo inferior derecho. Nódulo de 3 mm. de diámetro en el segmento basal lateral del lóbulo inferior izquierdo. Pequeños nódulos pulmonares bilaterales calcificados. Arbol tráqueo bronquial principal permeable. Ganglios subcarinales e hiliares derechos calcificados. Estructuras vasculares mediastínicas sin alteraciones salvo algunas placas calcificadas de las paredes aórticas. Cámaras cardíacas de tamaño normal. No se observa derrame pleural. No se observa derrame pericárdico. Nódulo hipodenso de 14 mm. de diámetro en el lóbulo tiroídeo izquierdo. Espondilosis dorsal.

Impresión diagnóstica:
Pequeños nódulos pulmonares de naturaleza indeterminada. Pequeños nódulos pulmonares calcificados de aspecto benigno. Ateromatosis cálcica aórtica.